TOMOGRAFÍA COMPUTADA DE TÓRAX

HALLAZGOS:
Árbol tráqueo-bronquial principal permeable. Ha aumentado el derrame pleural derecho, el izquierdo se mantiene de similar cuantía, asociado a condensaciones atelectasicas bibasales. Engrosamiento pleural nodular difuso de la pleura visceral y parietal. Disminución del neumotórax izquierdo. Notoria regresión del foco de condensación del segmento apicoposterior del lóbulo superior izquierdo Tubo de drenaje pleural sin cambios de posición. Grandes vasos mediastínicos de trayecto y calibre normal. Calcificaciones parietales del arco aórtico y arterias coronarias. Linfonodos mediastínicos de tamaño normal. Corazón de tamaño normal. Enfisema subcutáneo de la pared costal izquierda.

IMPRESIÓN:
Con respecto a estudio previo se mantiene derrame pleural bilateral, con aumento a derecha y regresion de la condensacion apicoposterior del LSI.